Tomografía computada de tórax

Hallazgos:
Árbol traqueo bronquial principal permeable. No se observan imágenes de condensación ni nódulos mayores de 4 mm. Enfisema pulmonar centrolobulillar bilateral de predominio en lóbulos superiores. No se observa derrame pleural ni neumotórax. La aorta ascendente mide 35 mm. Placas de ateroma calcificadas aórticas y en troncos supraaórticos. El tronco de la arteria pulmonar mide 26 mm. Linfonodos mediastínicos de tamaño normal. Corazón de tamaño normal. No se observa derrame pericárdico. Extensas calcificaciones en arterias coronarias. Imágenes focales hipodensas hepática de 10 mm en segmento IV B y cortical renal derecha de 14 mm, posiblemente quistes. Calcificaciones corticales en el riñón derecho.

Impresión:
Enfisema pulmonar. Ateromatosis cálcica aórtica, de troncos supraaórticos y de arterias coronarias.